TC de tórax
Descripción de hallazgos: Derrame pleural bilateral de gran cuantía, mayor a izquierda. Neumotórax derecho de moderada cuantía. Acentuado compromiso enfisematoso de ambos pulmones. Arbol traqueobronquial principal permeable. Focos de condensación periféricos en ambos lóbulos inferiores, posiblemente por fenómenos de atelectasia pasiva secundario al derrame. También se observa aumento de atenuación en “vidrio esmerilado” en el lóbulo inferior derecho, posiblemente por hipoventilación. No se observa defectos de llene sugerentes de trombo en arterias pulmonares hasta ramas segmentarias. Aumento de grosor del miocardio que alcanza aproximadamente 2 cm a nivel del septo. Imagen sugerente de trombo a nivel del origen del seno coronario. Calcificaciones en arterias coronarias. Calcificaciones en los velos aórticos.